Tomografía computada de tórax
Hallazgos: Examen técnicamente adecuado, con buena opacificación de la arteria pulmonar y sus ramas. No se observan defectos de lleno en el árbol arterial pulmonar compatibles con trombos. Tronco de arteria pulmonar de 38 mm de diámetro. Aumento de tamaño de las cámaras cardiacas derechas, con relación VD/VI > 1. Calcificación del aspecto inferior del anillo válvula mitral. Reflujo del contraste a la vena cava inferior y venas hepáticas. Calcificaciones parietales en aorta, vasos supraaórticos y coronarios. No se identifican adenopatías mediastínicas. Linfonodos mediastínicos calcificados, asociado a granuloma cálcico en lóbulo superior derecho. Árbol traqueo-bronquial principal permeable. Cambios fibróticos pulmonares bilaterales caracterizados por panal, bronquiectasias por tracción y retículo. Aumento de las opacidades en vidrio esmerilado parcheadas, de predominio periférico y mayor a derecha. En el segmento apical del lóbulo superior derecho impresiona forman una condensación. Superficies pleurales y pericardio sin alteraciones. Esqueleto torácico sin lesiones agresivas.
Impresión diagnóstica: Examen sin evidencias para tromboembolismo pulmonar. Mayor progresión de las opacidades pulmonares respecto a estudio previo, principalmente a derecha, patrón consistente con neumonía COVID-19. Enfermedad pulmonar difusa fibrosa. Resto sin cambios.